Tomografía computada de tórax
Descripción de hallazgos: Adecuado contraste en arteria pulmonar y ramas principales. No se observa defectos de llene sugerente de trombo en arteria pulmonar ni ramas principales. Diámetro de arteria pulmonar a nivel de la bifuracion 2,7 cm. Aorta toracica y ramas principales permeables, de calibre conservado. Corazon de forma y tamaño normales. Relacion Vd VI menor a 1. Pulmones adecuadamente insuflados. Traquea y bronquios principales permeables. No se observa focos de condensación ni derrame pleural. No se observa neumotórax. Mediastino sin alteraciones evidentes.
Impresión: Estudio sin evidencias de tromboembolismo pulmonar.